Tomografía computada de tórax
Hallazgos: Árbol traqueo-bronquial principal permeable. Ausencia de lóbulo medio. Nódulo adosado en el lóbulo superior derecho, de 4 mm (imagen 31). Bronquiolectasias por tracción en segmentos superiores y basales posteriores de ambos lóbulos inferiores. Engrosamiento septal irregular intra e interlobulillar biapical, mayor a derecha. También hay escasos septos intralobulillares engrosados en el segmento superior del lóbulo inferior derecho. Atelectasia cicatricial retráctil hacia posterior de ambos lóbulos inferiores mayor a derecha. No se observa derrame ni engrosamientos pleurales. Corazón de tamaño normal. Calcificaciones aórticas. Grandes vasos mediastínicos de trayecto y calibre normales. Ateromatosis aórtica. No se observan linfonodos mediastínicos aumentados de tamaño. Espondilosis, discopatía degenerativa y artrosis facetaría multisegmentaria. Acuñamiento anterior de cuerpos vertebrales T7 y T9, asociado a esclerosis. No se identifican lesiones óseas infiltrativas evidentes.
Impresión: Atelectasias cicatriciales en lóbulos inferiores, de aspecto postactínicas. Ateromatosis aórtica. Fracturas flexo compresivas dorsales no recientes. Pequeño nódulo pulmonar de aspecto benigno.